TOMOGRAFÍA COMPUTADA DE TÓRAX
HALLAZGOS: Examen técnicamente adecuado, con buena opacificación de la arteria pulmonar y sus ramas. No se observan defectos de llene en el árbol arterial pulmonar compatibles con trombos. Tronco de la arteria pulmonar de calibre normal, mide 22 mm a nivel de la bifurcación. Cámaras cardiacas de tamaño conservado, con relación VD/VI < 1. Grandes vasos mediastínicos de calibre trayecto normales. Superficies pleurales y pericardio sin alteraciones. Leve derrame pleural bilateral, mayor a derecha. Adenopatías subcarinales, paratraqueal inferior derecha y subaórtica de hasta 14 mm. Árbol traqueo-bronquial principal permeable. Numerosos focos de condensación bilaterales, de predominio periférico, asociados a engrosamiento septal interlobulillar bibasal. No se observan nódulos sospechosos. Esqueleto torácico sin lesiones. Leve espondilosis dorsal.
IMPRESIÓN: Examen sin evidencias de tromboembolismo pulmonar. Signos de neumonía multifocal. Apariencia atípica para neumonía por COVID-19. Derrame pleural bilateral leve. Adenopatías mediastínicas, inespecíficas.